Tomografía computada de tórax

Descripción de hallazgos:
Árbol tráqueo-bronquial principal permeable. Grandes vasos mediastínicos de trayecto y calibre normal. Tronco de arteria pulmonar de calibre normal, mide 25 mm. Pulmones bien insuflados, sin imágenes de condensación. Múltiples nódulos de distribución al azar, el mayor de 4 mm en el segmento basal anterior del LII. No se observa derrame pleural. No se observa linfonodos mediastínicos aumentados de tamaño. Corazón de tamaño normal. No se observa derrame pericárdico. Calcificaciones parietales del arco aórtico. Nódulo tiroídeo izquierdo, sólido quístico, de 20 x 31 mm, que se sugiere estudiar en forma dirigida.

Impresión:
Numerosos nódulos pulmonares compatibles con implantes secundarios. Ateromatosis calcica aórtica. Nodulo tiroídeo izquierdo.